TOMOGRAFÍA COMPUTADA DE TÓRAX

HALLAZGOS:
Árbol tráqueo-bronquial principal permeable, sin defectos endoluminales ni saliente de perfil. Pulmones bien insuflados, sin sombras de condensación. Se observan alrededor de 10 pequeños nódulos pulmonares, de predominio a derecha, no mayores de 3 mm de diámetro. No se observa derrame pleural. Cavidades cardiacas de tamaño normal. Grandes vasos mediastínicos de trayecto y calibre normal. No se observa linfonodos mediastínicos aumentados de tamaño.

IMPRESIÓN:
Pequeños nódulos pulmonares de aspecto indeterminado